HALLAZGOS:
Luego de la administración de medio de contraste endovenoso se obtiene adecuada opacificación del tronco de la arteria pulmonar, sus ramas principales, lobares y segmentarias, sin identificarse defectos de llenado sugerentes de troboembolismo pulmonar. Tronco de la arteria pulmonar de calibre dentro de límites normales. Árbol tráqueo-bronquial principal permeable, con tubo endotraqueal a 38mm de la carina. Grandes vasos mediastínicos de trayecto y calibre normal. Hay importante engrosamiento septal difuso, asociado a áreas en ¨vidrio esmerilado¨ en regiones centrales y lóbulos superiores, de distribución simétrica. Estos hallazgos se asocian a condensaciones atelectasicas en las porciones dependientes de ambos lóbulos inferiores y parcialmente los superiores y medio y leve derrame pleural bilateral. No se observa linfonodos mediastínicos aumentados de tamaño. Corazón de tamaño normal, con adecuada relación entre las cámaras.

IMPRESIÓN:
Los hallazgos descritos, considerando los antecedentes clínicos de la paciente, son sugerentes de un edema pulmonar agudo por permeabilidad. Derrame pleural bilateral leve.